Tomografía computada de tórax

Descripción de hallazgos:
Árbol traqueo-bronquial principal permeable. Pulmones adecuadamente insuflados, sin imágenes de condensación ni nódulos Pleura y pericardio sin alteraciones. Corazón de tamaño normal. Extenso defecto de llene en la fase contrastada a nivel de la vena yugular interna derecha, con dilatación del vaso a ese nivel y presencia de cambios en la atenuación del tejido graso adyacente, compatible con trombo agudo; dicho trombo se extiende desde la vena yugular interna derecha hasta la vena cava superior, a la altura del cayado de la vena ácigos. Grandes vasos mediastínicos de trayecto normal. El tronco de la arteria pulmonar mide 28 mm y la raíz de la Aorta mide 32 mm. No se observan linfonodos mediastínicos aumentados de tamaño. Esqueleto torácico sin lesiones. Reservorio de quimioterapia con vía de ingreso subclavio izquierdo y extremo distal a nivel de vena cava superior Nódulo hipodenso en el aspecto posterior del lóbulo tiroideo izquierdo de 6 mm.

Impresión:
Signos tomográficos de trombosis venosa aguda con extensión desde la vena yugular interna derecha hasta vena cava superior a la altura del cayado de la vena ácigos. Nódulo hipodenso tiroideo izquierdo.